Tomografía computada de tórax

Hallazgos:
Aorta torácica de calibre y trayecto conservados en todos sus segmentos, con placas de ateromatosis parietales parcialmente calcificadas. No se observan signos de hematoma intramural, disección, aneurismas ni ulceras. Escasas placas cálcicas en válvula aórtica. Ateromatosis cálcica de arteria desdendente anterior y circunfleja. Tronco de la arteria pulmonar de 23 mm de diámetro. Corazón de tamaño normal. Linfonodos mediastínicos de tamaño normal. Superficies pleurales y pericardio sin alteraciones. Árbol traqueo-bronquial principal permeable. Escaso enfisema paraseptal. Retracción pleural y pequeña opacidad pulmonar con bronquiectasias en región anteromedial del lóbulo superior izquierdo, de aspecto cicatricial. Pulmones adecuadamente insuflados, sin imágenes de condensación. Nódulo adosado a la cisura mayor derecha de 5 mm y otro adosado a la cisura mayor izquierda de 4 mm. Nódulo de 4 mm en segmento medial del lóbulo medio. Pseudoartrosis de clavícula derecha. Secuela de fractura del 5° arco costal anterior derecho.

Impresión diagnóstica:
Nódulo pulmonar derecho en lóbulo medio de naturaleza indeterminada y nódulos adosados a superficies pleurales, de aspecto no agresivo.